Hallazgos:
Aorta torácica permeable. No se observa flap de disección, hematoma intramural ni cambios del tejido adiposo periaórtico. Troncos supraaórticos permeables de calibre normal. Como variante anatómica, la arteria vertebral izquierda nace del arco aórtico. De la aorta descendente nace la arteria gastroduodenal, luego hay un tronco común para las arterias hepática, esplénica y mesentérica superior, luego tres finas arterias renales derechas y una rama polar superior para el riñón izquierdo además de la arteria renal principal izquierda. Válvula aórtica con tres velos. Medidas de la aorta: Segmento Medida (mm) Anillo valvular 23 x 29 Porción sinusal 37 x 38 x 42 Unión sino-tubular 28 x 31 Aorta ascendente proximal 27 x 28 Aorta ascendente distal 23 x 25 Arco aórtico transverso 19 x 21 Istmo 22 x 24 Aorta supradiafragmática 18 x 19 Aorta infradiafragmática 19 x 20 Aorta a la altura de las arterias renales 16 x 17 Tronco de la arteria pulmonar de 24 mm de diámetro. Corazón de tamaño normal. El origen de las arterias coronarias es normal, el tronco izquierdo es un vaso corto. Linfonodos mediastínicos de tamaño normal. Superficies pleurales y pericardio sin alteraciones. Árbol traqueo-bronquial principal permeable. Pulmones adecuadamente insuflados, sin imágenes de condensación ni nódulos. Esqueleto torácico sin lesiones de carácter agresivo. Disminución de altura anterior de los cuerpos vertebrales T11 y T12.

Impresión diagnóstica:
Dilatación de la raíz aórtica. Acuñamientos vertebrales dorsales inferiores.